TC DE TÓRAX

DESCRIPCIÓN DE HALLAZGOS:
Leve enfisema de partes blandas cervical, torácico y abdominal de predominio derecho y neumoperitoneo, impresionan en contexto postquirúrgico. Tráquea y bronquios principales permeables, de calibre normal. Atelectasias en lóbulos inferiores asociadas a derrame pleural bilateral leve. No se observa condensación, nódulos sospechosos ni neumotórax. Pequeños nódulos calcificados en el lóbulo superior izquierdo, benignos. No se observa linfonodos mediastínicos mayores de 10 mm. Corazón de tamaño normal. Sin derrame pericárdico. Grandes vasos mediastínicos de trayecto y calibre normal. Esqueleto torácico sin lesiones infiltrativas.

IMPRESIÓN:
Atelectasias basales bilaterales y derrame pleural bilateral leve.